Tomografía computada de tórax

Hallazgos:
Árbol tráqueo-bronquial principal permeable. No se observa derrame pleural, imágenes de condensación ni nódulos sospechosos. Banda parenquimatosa retráctil en el segmento apical del LSD y opacidades reticulares subpleurales asociadas a bronquiolectasias en LSD y LM como cambios post actínicos, sin variación. Nódulo subpleural en segmento apical del lóbulo superior derecho (imagen 47), compatible con un linfonodo intrapulmonar. Resto de superficies pleurales y pericárdica sin alteraciones. Vena cava inferior interrumpida, drenando a través de sistema ácigo-hemiácigos. Resto de los vasos mediastínicos sin alteraciones. No se observa linfonodos mediastínicos aumentados de tamaño. Corazón de tamaño normal. Esqueleto torácico sin lesiones de aspecto agresivo evidentes. Cambios degenerativos de columna vertebral. Marcadores metálicos en mama derecha. Aumento de atenuación en la región axilar derecha, donde antes se observan las adenopatías axilares, acorde con antecedentes de cambios postquirúrgicos de resección ganglionar. En este control no se identifican lesiones nódulos ni adenopatías axilares derechas.

Impresión:
Cambios post quirúrgicos de resección ganglionar de axila derecha. Cambios post actínicos del campo pulmonar derecho sin variación. Resto del examen sin cambios.